Informe de TC de tórax
Hallazgos: Árbol tráqueo-bronquial principal permeable. Tiroídes aumentado de tamaño, con varios nódulos, el mayor de ellos hipodenso, con calcificación central que mide hasta 7 mm. Grandes vasos mediastínicos de trayecto y calibre normal. Pulmones bien insuflados, con moderado enfisema centrolubilillar y paraseptal bilateral de predominio en lóbulos superiores. No se observa derrame pleural. No se observa linfonodos mediastínicos aumentados de tamaño. Corazón de tamaño normal. Cambios degenerativos de columna dorsal.
Impresión diagnóstica: Enfisema centrolubilillar y paraseptal bilateral. Bocio multinodular.